Tomografía computada de tórax
Hallazgos: Árbol tráqueo bronquial principal permeable. Enfermedad pulmonar difusa caracterizada por áreas de atenuación en vidrio esmerilado, atenuación en mosaico, y zonas de fibrosis (bronquiectasias por tracción) de distribución periférica y central peribroncovascular. El componente de fibrosis es tanto en lóbulos superiores como inferiores. No se observa mayor compromiso respecto al examen previo. No se observa áreas de panalización. Las adenopatías mediastinicas presentes en examen previo no presentan variaciones. No se observa derrame pleural. Aorta de calibre normal. Aumento de calibre de arteria pulmonar, sin cambios respecto a examen previo. Corazón de tamaño normal. Sin alteraciones pericárdicas.
Impresión: Enfermedad pulmonar difusa, con elementos de fibrosis, con patron no tipico de UIP. Por la distribución peribroncovascular y en los lóbulos superiores, un diagnóstico diferencial a considerar es la neumonitis por hipersensibilidad en estadio crónico. No presenta cambios respecto a examen de enero del 2012. Dilatación de la arteria pulmonar, hallazgo de escaso valor predicativo para hipertensión pulmonar en el contexto de enfermedad pulmonar intersticial.